Tomografía computada de tórax
Descripción de hallazgos: Árbol tráqueo-bronquial principal permeable. Grandes vasos mediastínicos de trayecto y calibre normal. Opacidades de ocupación del espacio alveolar en ambos lobulos inferiores, mas a derecha, mezcladas con opacidades en “vidrio esmerilado” y densidades centrolobulillares, estas ultimas comprometiendo tambien los lobulos superiores. Algunas densidades centrolobulillares tienen configuración en “arbol en brote”. Aumento de grosor de los septos interlobulillares y dl intersticio axial peribroncovascular. Derrame pleural laminar bilateral. No se observa derrame pericardico. Corazón de tamaño normal.
Impresión: En el contexto de una paciente con Lupus, el diagnostico diferencial incluye cuadro infeccioso multifocal, neumonitis lupica, hemorragia alveolar. El marcado componente intersticial asociado, si bien puede corresponder a manifestación de las entidades antes mencionadas, también puede traducir un componente de congestión pulmonar asociado ¿sobrecarga de volumen?